Informe de TC de tórax

Descripción de hallazgos:
Vía aérea principal permeable. No se observa focos de condensación ni nódulos pulmonares sospechosos. No se observa derrame pleural. Grandes vasos mediastínicos permeables y de calibre normal. Corazón de tamaño normal. Calcificaciones coronarias. No se observa adenopatías. Esqueleto torácico sin lesiones traumáticas ni destructivas.

Impresión:
Sin hallazgos significativos.